TC de tórax
Antecedentes clínicos: Protocolo quirúrgico para ingreso a UPC.
Hallazgos: Vía aérea principal permeable. Traqueocele posterolateral derecho de 14mm. No se observan focos de condensación ni nódulos sospechosos. Bandas parenquimatosas en ambos lóbulos inferiores algo mayores a derecha, posiblemente atelactásicas. Han aumentado respecto a lo que era posible comparar con Pielotac de 05/05/2020. Corazón de tamaño normal. Superficies pleurales y pericardio sin alteraciones. Grandes vasos mediastínicos de calibre normal. No observo adenopatías mediastínicas. Esqueleto torácico sin lesiones agresivas. Leve aumento de tamaño difuso de la glándula tiroides. En segmentos visibles del abdomen persiste el aumento de volumen del riñón derecho de aspecto edematoso y los signos de edema perirrenal. La vesícula y los cálculos parcialmente calcificados en el cístico no muestran cambios.
Impresión: Opacidades en bandas bibasales posiblemente atelectásicas, que han aumentado. Leve bocio. Resto del estudio sin cambios significativos.